TC de tórax
Hallazgos: Tráquea y bronquios fuentes permeables. Derrame pleural bilateral moderado a extenso, algo mayor a izquierda, con densidad de agua y sin signos de loculación. Engrosamiento pleural nodular de 15 mm en la língula. Atelectasia completa del lóbulo inferior izquierdo y parcial del lóbulo inferior derecho, lóbulo medio y lóbulo superior izquierdo. Ha aumentado el engrosamiento septal pulmonar bilateral asociado a micronódulos bilaterales. No se observa neumotórax. Grandes vasos mediastínicos permeables. Dilatación del tronco arteria pulmonar, mide 35 mm. Corazón de tamaño conservado, líquido pericárdico laminar. Sonda enteral avanzada a abdomen. Adenopatías cervicales inferiores derechas, mediastínicas prevasculares bilaterales, paratraqueales superiores derechas e inferiores bilaterales, subcarinales e hiliares bilaterales, con áreas hipodensas, de hasta 17 mm en el eje menor. También hay algunas adenopatías en el ligamento gastrohepático. Sin lesiones óseas de carácter agresivo.
Impresión: Extenso derrame pleural bilateral mayor a izquierda. Aumento del compromiso intersticio nodular pulmonar bilateral. Signos de hipertensión pulmonar. Adenopatías cervicales inferiores derechas, hiliares y mediastínicas bilaterales.